Informe de TC de tórax
Hallazgos: Vía aérea principal permeable. No se identifica focos de condensación. Pequeño nódulo calcificado de 2 mm. en el segmento basal medial del lóbulo inferior derecho, benigno. No se observa nódulos pulmonares sospechosos. No se observa derrame pleural. Superficies pleurales lisas. Corazón de tamaño normal. Grandes vasos del mediastino sin alteraciones. Nódulo sólido en el tejido adiposo paracardíaco derecho de 11 x 18 mm. Linfonodo retrocrural derecho de 7 mm. Masa sólida tiroidea izquierda heterogénea, de 49 x 33 x 38 mm con extensión intratorácica y leve desplazamiento a derecha de la tráquea. Espondilosis, discopatía degenerativa y artrosis facetaría multisegmentarias.
Impresión diagnóstica: Adenopatías paracardíaca y retrocrural derechas. Bocio nodular con extensión intratorácica.